Tomografía computada de tórax
Descripción de hallazgos: Examen limitado por artefacto de movimiento respiratorio, sin embargo, con buena opacificación de la arteria pulmonar y sus ramas. No se observa defectos de llenado en el árbol arterial pulmonar hasta nivel segmentario compatibles con trombos. Tronco de la arteria pulmonar de 26 mm de diámetro. Cámaras cardiacas de tamaño conservado, con relación VD/VI < 1. No se observa linfonodos mediastínicos aumentados de tamaño. Derrame pleural bilateral, leve a izquierda y moderado a derecha. Atelectasia completa del lóbulo inferior derecho y parcial de los lóbulos medio e inferior izquierdo. Árbol traqueo-bronquial principal permeable. Ascenso del hemidiafragma derecho. Esqueleto torácico sin lesiones. Catéter venoso central con extremo distal en vena cava superior. Mínimo enfisema de partes blandas de la pared torácica anterior e inferior, en contexto postquirúrgico.
Impresión: Examen sin evidencias de tromboembolismo pulmonar. Derrame pleural bilateral, leve a izquierda y moderado a derecha. Atelectasias bilaterales.